Hallazgos:
Examen técnicamente adecuado, con buena opacificación de la arteria pulmonar y sus ramas. No se observan defectos de llene en el árbol arterial pulmonar compatibles con trombos. Tronco de la arteria pulmonar de 27 mm de diámetro. Cámaras cardiacas de tamaño conservado, con relación VD/VI < 1. Mínimo derrame pericárdico. Grandes vasos mediastínicos sin alteraciones. No se observan linfonodos mediastínicos aumentados de tamaño. Leve derrame pleural bilateral, mayor izquierda. Árbol traqueo-bronquial principal permeable. Pulmones sin imágenes de condensación ni nódulos sospechosos. Pequeña atelectasia subsegmentaria basal izquierda. Esqueleto torácico sin lesiones. Catéter yugular derecho con extremo distal en vena cava superior.

Impresión:
Examen sin evidencias de tromboembolismo pulmonar. Leve derrame pleural bilateral, mayor a izquierda.